Informe de TC de tórax
Antecedentes clínicos: Inmunosupresión farmacológica. Sepsis de foco no precisado.
Hallazgos: Tráquea y bronquios permeables. Escasas imágenes de enfisema pulmonar. Opacidades hipoventilatorias posteriores bilaterales. Banda atelectásica subsegmentaria en el lóbulo inferior derecho. No se observan focos de condensación o nódulos mayores de 4 mm. Superficies pleurales normales. Aorta torácica y arteria pulmonar de calibre conservado. Corazón de tamaño normal. Linfonodos hiliares y mediastínicos de tamaño normal. Estructura ósea sin lesiones destructivas o infiltrativas.
Impresión: Examen sin hallazgos sugerentes de un compromiso infeccioso en el tórax.